Tomografía computada de tórax
Hallazgos: Vía aérea principal permeable, con secreciones a nivel de la carina y bronquio lobar superior izquierdo. Enfermedad pulmonar difusa caracterizada por bronquiectasias y bronquiolectasias por tracción y extensa panalización, de predominio periférico y basal, que impresiona de leve mayor cuantía que en examen previo. Han aparecido opacidades en vidrio esmerilado extensas difusas, que comprometen prácticamente todos los segmentos pulmonares, excepto el lóbulo superior izquierdo. No se delimitan nódulos sospechosos. Leve derrame pleural izquierdo. Grandes vasos mediastínicos de calibre conservado. Calcificaciones parietales aórticas. Corazón de tamaño normal. Leve derrame pericárdico. Calcificaciones coronarias. Linfonodos mediastínicos prevasculares y paratraqueales inferiores bilaterales levemente aumentados de tamaño hasta 11 mm. Linfonodos hiliares calcificados. Esqueleto torácico sin lesiones destructivas. Leve acuñamiento anterior de los cuerpos vertebrales T12, L2, C6 y C7.
Impresión diagnóstica: Enfermedad pulmonar difusa con patrón consistente con UIP, con leve progresión, con vidrio esmerilado difuso sobreagregado, que puede ser de origen inflamatorio - infeccioso o traducir exacerbación. Leve derrame pleural izquierdo y leve derrame pericárdico. Pequeñas adenopatías mediastínicas. Ateromatosis aortocoronaria.